Tomografía computada de tórax

Descripción de hallazgos:
Árbol tráqueo-bronquial principal permeable. Aumento bilateral del calibre de bronquios segmentarios, más acentuado en los segmentos basales. Aumento de densidad en vidrio esmerilado bilateral con patrón en mosaico en los lóbulos inferiores. Pequeñas áreas de enfisema centrolobulillar en ambos lóbulos superiores. No se identifica focos de condensación ni nódulos pulmonares mayores de 3 mm. No se observa derrame pleural. Grandes vasos mediastínicos de trayecto y calibre normal. Calcificaciones parietales aórticas. Corazón de tamaño normal, sin derrame pericárdico. Linfonodos mediastínicos levemente aumentados de tamaño. Esteatosis hepática.

Impresión:
Leve enfisema pulmonar. Signos de enfermedad pulmonar difusa con patrón en vidrio esmerilado que dado el antecedente de tabaquismo sugiere una neumonía intersticial descamativa. Ateromatosis con calcificaciones aórticas. Se sugiere considerar evaluación histológica.